Hallazgos:
Árbol traqueo bronquial principal permeable. Grandes vasos mediastínicos de calibre normal. Persistencia de las imágenes del reticulado intralobulillar asociado a bronquioloectasias por tracción del lóbulo superior derecho. Engrosamiento septal bilateral de predominio en el lóbulo izquierdo sin cambios significativos respecto a examen previo. Engrosamiento pleural nodular que compromete la pleural parietal y mediastínica sin cambios significativos respecto a examen previo. Nódulos pulmonares menores a 5 mm, sin cambios respecto a examen previo. No se observan linfonodos mediastínicos ni axilares aumentados de tamaño. No se observa derrame pleural ni neumotórax. Corazón de tamaño normal. Mínimo derrame pericárdico. Nódulos tiroideo, el mayor de ellos de 17 mm, sin cambios significativos respecto a examen previo. En ventana ósea no se observan lesiones evidentes.

Impresión:
Control de cáncer de mama con compromiso pleural y linfático sin cambios significativos respecto a examen previo. Pequeños nódulos estables.